TC de tórax
Hallazgos: Examen técnicamente adecuado, con buena opacificación de la arteria pulmonar y sus ramas. No se observan defectos de llene en el árbol arterial pulmonar compatibles con trombos. Tronco de la arteria pulmonar de calibre normal, mide 22 mm de diámetro. Cámaras cardiacas de tamaño conservado, con relación VD/VI < 1. Grandes vasos mediastínicos sin alteraciones. Ateromatosis calcificada aortocoronaria. No se observan linfonodos mediastínicos aumentados de tamaño. Superficies pleurales y pericardio sin alteraciones. Árbol traqueo-bronquial principal permeable. Pulmones adecuadamente insuflados, sin imágenes de condensación ni nódulos pulmonares. Esqueleto torácico sin lesiones destructivas ni infiltrativas.
Impresión: Examen sin evidencias de tromboembolismo pulmonar. Leve patrón de atenuación en mosaico bilateral, lo que puede reflejar cambios obstructivos de la vía aérea distal. Ateromatosis aortocoronaria.